Tomografía computada de tórax

Descripción de hallazgos:
Árbol traqueo bronquial principal permeable. Enfermedad pulmonar difusa caracterizada por leves opacidades bilaterales reticulares, asociadas a algunas bronquiolectasias y bronquiectasias por tracción, de localización cortical en segmentos anteriores de los lóbulos superiores, língula y lóbulos inferiores. No se visualizan imágenes de condensación ni nódulos sospechosos. Corazón de tamaño normal. Calcificaciones coronarias. Grandes vasos mediastínicos de trayecto y calibre normales. Tronco de la arteria pulmonar de calibre normal. Linfonodos mediastínicos paratraqueales inferiores izquierdos de hasta 10 mm. Superficies pleurales y pericárdicas de aspecto conservado. Esqueleto torácico sin lesiones destructivas. Dilatación difusa del esófago torácico con abundante contenido líquido y gas. Calcificaciones de hasta 4 mm en el seno renal izquierdo, pudieran corresponder a cálculos.

Impresión diagnóstica:
Signos de enfermedad intersticial pulmonar leve con fibrosis y dilatación esofágica, que impresionan en contexto de enfermedad de base. Ateromatosis coronaria.